Tomografía computada de tórax

Antecedentes clínicos:
Carcinoma de glándula salivar menor. Palar duro.

Descripción de hallazgos:
Vía aérea principal permeable. Escasas secreciones traqueales. No se observan imágenes de condensación. No se observan nódulos pulmonares sospechosos. Atelectasia cicatricial en lóbulo superior derecho y 2 nódulos con patrón de calcificación benigna de 12 y 7 mm. Bandas atelectásicas subsegmentarias en el segmento medial del lóbulo medio y língula. Pericardio fino, sin derrame. Superficies pleurales sin alteraciones. Corazón de tamaño normal. Grandes vasos mediastínicos de calibre y trayecto normal. Tronco arterial pulmonar de 24 mm. No se observan linfonodos mediastínicos aumentados de tamaño. Dos pequeños linfonodos paracardíacos de 6 mm. Leve aumento de tamaño difuso de la glándula tiroides. Espondilosis dorsal. No se observan lesiones óseas traumáticas ni destructivas evidentes en esqueleto torácico.

Impresión diagnóstica:
Estudio sin evidencia de diseminación torácica de primario conocido. Bocio difuso.